Hallazgos:
Vía aérea principal permeable. No se observan focos de condensación. Persiste tenue opacidad en vidrio esmerilado en el segmento apical del lóbulo superior derecho de 8 mm (imagen 66). Los nódulos pulmonares visualizados en examen previo no muestran variaciones. No han aparecido nuevos nódulos. Corazón de tamaño normal. No se observa derrame pleural ni pericárdico. Aumento de calibre del tronco de la arteria pulmonar hasta 31 mm, sin cambios. Aorta de calibre normal. Linfonodos mediastínicos de tamaño normal. No se observa lesiones infiltrativas del esqueleto torácico.

Impresión:
Nódulos pulmonares bilaterales de naturaleza indeterminada, sin cambios respecto a examen previo. Aumento de calibre del tronco de la arteria pulmonar.